Tomografía computada de tórax

Hallazgos:
Tráquea y bronquios principales permeables. Leve engrosamiento bronquial de predominio en lóbulos superiores. Focos de condensación bilaterales y pequeños focos de relleno alveolar de distribución predominante peribroncovascular y periféricos, algunos marginados parcialmente por vidrio esmerilado, con mayor compromiso de lóbulos superiores. Existe un foco de mayor tamaño en región apical derecha que presenta broncograma aéreo en su espesor. Se asocian a leve engrosamiento bronquial. Atelectasia parcial y banda parenquimatosa del lóbulo superior derecho. Escasos quistes aéreos paraseptales en lóbulos superiores, posiblemente por dilatación de la vía aérea distal. No se observa derrame pleural. Pericardio sin alteraciones. Grandes vasos mediastínicos de calibre conservado. Placas parietales calcificadas aórticas y en vasos supraaórticos. Corazón de tamaño normal. Calcificaciones en el plano del anillo aórtico y en vasos coronarios. Adenopatías mediastínicas paratraqueales superiores e inferiores bilaterales y subcarinales de hasta 15 mm. Adenopatías hiliares bilaterales de hasta 12 mm. Linfonodos prevasculares de 6 mm. Algunos linfonodos cervicales bajos derechos de hasta 10 mm. Esqueleto torácico sin lesiones de aspecto destructivo evidentes. Cambios degenerativos en columna.

Impresión diagnóstica:
Numerosos focos de condensación y relleno alveolar multifocales, de aspecto inflamatorio infeccioso. Adenopatías mediastínicas e hiliares bilaterales. Ateromatosis aortocoronaria y de vasos supraaórticos.